Descripción de hallazgos: Examen técnicamente adecuado, con buena opacificación de la arteria pulmonar y sus ramas. No se observan defectos de llene en el árbol arterial pulmonar compatibles con trombos. Tronco de la arteria pulmonar de 22 mm de diámetro. Cámaras cardiacas de tamaño conservado, con relación VD/VI < 1. Grandes vasos mediastínicos sin alteraciones. Linfonodos supraclaviculares izquierdos, paratraqueales bilaterales superiores e inferiores, subcarinales y prevasculares aumentados de tamaño hasta 13 mm, estos últimos agrupados. Derrame pleural bilateral, mayor a derecha. Moderado derrame pericárdico. Aumento de tamaño de la masa descrita en la región central del segmento superior del lóbulo inferior derecho, la que mide actualmente aproximadamente 36 x 30 mm, y que compromete los bronquios subsegmentarios. Han aparecido múltiples focos de relleno alveolar tanto en el LID como en el LSD, con aspecto de implantes secundarios. Múltiples opacidades en vidrio esmerilado principalmente en el LSI y bandas parenquimatosas densas.
Impresión diagnóstica: Examen sin evidencias de tromboembolismo pulmonar. Masa pulmonar del lóbulo inferior derecho, de aspecto neoplásico con focos de relleno alveolar multifocal que pueden corresponder a implantes secundarios, sin poder descartar compromiso infeccioso subyacente. Adenopatías supraclaviculares izquierdas y mediastínicas. Moderado derrame pericárdico. Derrame pleural bilateral, mayor a derecha.